Tomografía computada de tórax

Antecedentes clínicos:
Ca de colon operado en 2016 etapa III. Se dispone tomografía computada de enero de 2018 para comparar.

Hallazgos:
Tráquea y bronquios principales bifurcación de calibre normal. Persisten imagenes pseudonodulares de 4 mm en segmento basal posterior del lóbulo inferior derecho (219) y segmento basal lateral del lóbulo inferior izquierdo (193) y nódulos basales lateral y anteromedial del lóbulo inferior izquierdo de 4 mm sin cambios de tamaño (imágenes 252 y 224). No se han agregado nuevas lesiones nodulares pulmonares ni áreas de condensación. Superficies pleurales lisas. Corazón de tamaño normal. Arteria pulmonar de calibre normal. Aorta de calibre y trayecto normales. Vena cava superior y troncos vasculares supraaórticos de calibres conservados. Catéter venoso de quimioterapia yugular derecho con extremo distal en vena cava superior. No se han agregado adenopatías mediastínicas ni axilares. Prótesis mamarias bilaterales. No se han agregado lesiones óseas destructivas, foco de enostosis en cuerpo vertebral dorsal.

Impresión:
Nódulos pulmonares en lóbulos inferiores, estables.